Informe de TC de tórax
Hallazgos: Vía aérea principal permeable. Discreta dilatación bronquial. Ha aparecido una opacidad pulmonar nodular periférica en el LII (I:250), mide 15 mm, asociada a retracción del parénquima adyacente y bronquiolectasias. Respecto al conglomerado de nódulos en la región apical-posterior del LSI se observa regresión de los nódulos en vidrio esmerilado y disminución del tamaño del nódulo sólido que mide 5 mm versus 8 mm. La opacidad focal y las bronquiolectasias por tracción adyacentes a estos últimos no muestran variaciones. También han aparecido algunas densidades nodulares de hasta 7 mm en el lóbulo superior izquierdo. Lesiones cicatriciales en LSD y granuloma calcificado a este nivel sin cambios. Atelectasias en banda basales bilaterales, de mayor tamaño a derecha. Mínimo enfisema pulmonar paraseptal. Pericardio sin alteraciones. No se observa derrame pleural significativo. Grandes vasos mediastínicos de trayecto y calibre normales. El tronco de la arteria pulmonar mide 21 mm. Ateromatosis en arterias coronarias. No se observa adenopatías mediastínicas. Presencia de escaso tejido tímico en el mediastino anterior. No se identifican lesiones óseas traumáticas ni infiltrativas.
Impresión diagnóstica: Control de nódulos pulmonares, con resolución de los nódulos de mayor tamaño del lóbulo superior izquierdo y aparición de una opacidad focal en el lóbulo inferior izquierdo y de pequeños nódulos en el lóbulo superior izquierdo. Por su comportamiento, considerar etiología inflamatoria. Ateromatosis de arterias coronarias. Mínimo enfisema pulmonar.